INFORME DE TC DE TÓRAX
DESCRIPCIÓN DE HALLAZGOS: Vía aérea principal permeable. No se observa focos de condensación. No se observa nódulos pulmonares. Ascenso del hemidiafragma derecho. Atelectasias subsegmentarias bibasales y en la língula. Derrame pleural leve bilateral, algo mayor a izquierda. Corazón de tamaño normal. Grandes vasos mediastínicos de trayecto y calibre normales. Calcificaciones en el anillo mitral y en válvula aórtica. Ateromatosis cálcica del arco aórtico y arteria subclavia derecha, no significativas. No se identifica adenopatías mediastínicas. Linfonodos axilares y retropectorales aumentados de tamaño hasta 14 mm. No se visualiza lesiones óseas traumáticas o destructivas. Catéter venoso yugular derecho con extremo distal en vena cava superior.
IMPRESIÓN: Adenopatías axilares y retropectorales bilaterales. Derrame pleural leve bilateral. Ateromatosis aórtica y de troncos supraaórticos.